INFORME DE TC DE TÓRAX
HALLAZGOS: Árbol tráqueo-bronquial principal permeable. Grandes vasos mediastínicos de trayecto y calibre normal, con una pequeña placa calcica parietal en arco aórtico. Derrame pleural bilateral leve - moderado mayor a derecha, asociado a leve atelectasia de las ambas bases pulmonares. Ascenso de ambos hemi diafragmas. Bandas atelectasicas bibasales. No se observan nódulos. No se observa linfonodos mediastínicos aumentados de tamaño. Corazón de tamaño normal. Leve derrame pericardico.
IMPRESIÓN: Derrame pleural bilateral leve - moderado mayor a derecha, asociado a leve atelectasia bibasal. Leve derrame pericardico. Ascenso de ambos hemi diafragmas.